INFORME DE TC DE TÓRAX
HALLAZGOS: Tráquea y bronquios permeables. No se observan focos de condensación ni nódulos sospechosos. Enfisema pulmonar de predominio centrolobulillar sin cambios. Superficies pleurales normales, sin derrame. Corazón y grandes vasos sin variaciones. No se observan adenopatías hiliares o mediastínicas. No se identifican lesiones óseas.
IMPRESIÓN DIAGNÓSTICA: Examen sin hallazgos sugerentes de recidiva o diseminación de su enfermedad en el tórax.